HALLAZGOS:
Arbol tráqueo bronquial principal permeable. Derrame pleural bilateral de moderada cuantía a izquierda y laminar a derecha. No se observa realce ni engrosamiento de las hojas pleurales. Derrame pericárdico laminar, con discreto engrosamiento y realce del pericardio. Condensación periférica en el segmento basal del lóbulo inferior izquierdo, posiblemente por fenómenos de atelectasia pasiva secundario al derrame pleural. Cámaras cardíacas de tamaño normal. No se observa linfonodos mediastínicos aumentados de tamaño.

IMPRESIÓN:
Derrame pleural bilateral y derrame pericárdico. Considerar un cuadro de poliserositis.